TOMOGRAFÍA COMPUTADA DE TÓRAX
DESCRIPCIÓN DE HALLAZGOS: Árbol traqueo-bronquial principal permeable con desviación a derecha. Engrosamiento de las paredes bronquiales. Leve enfisema centrolobulillar y paraseptal. Engrosamiento pleuro-pulmonar retráctil en ambos vértices pulmonares, mayor a derecha, asociado a bronquioectasias por tracción, importante disminución de volumen de ambos lóbulos superiores y lóbulo medio, de aspecto cicatricial. Foco de condensación en lóbulo inferior izquierdo, con algunas opacidades en vidrio esmerilado en su periferia , asociado a atelectasia pasiva de los segmentos basales. No se observa nódulos de aspecto sospechosos. Leve derrame pleural bilateral mayor izquierda, de densidad líquida sin tabicaciones. Corazón de tamaño normal. Gran hernia hiatal con ascenso gástrico al tórax, en estas condiciones se observa las paredes engrosadas, posiblemente por falta de distensión. Las regiones cardial y pilórica conservan su posición, pero la curvatura mayor se encuentra hacía superior. Dicha hernia impronta las cámaras cardiacas hacia anterior. Restantes vasos mediastínicos de trayecto y calibre conservados. Moderada ateromatosis parcialmente calcificada aórtica, de mayor cuantía en arco aórtico. Catéter venoso central yugular derecho, con extremo distal en vena cava superior. Fracturas por acuñamiento de los cuerpos vertebrales T12-L1.
IMPRESIÓN: Foco de condensación en el lóbulo inferior izquierdo, asociado a atelectasia pasiva y leve derrame pleural. Gran hernia hiatal con ascenso gástrico al tórax y rotación organoaxial. Cicatrices pleuroparenquimatosas en ambos lóbulos superiores y el lóbulo medio, de aspecto secuelar. Ateromatosis cálcica aortica. Fracturas por acuñamiento de los cuerpos vertebrales T12-L1.